TC de tórax
Descripción de hallazgos: Árbol traqueo-bronquial principal permeable. Tenues opacidades reticulares lineales periféricas asociadas a algunas bronquiectasias por tracción, de mayor predominio hacia los lóbulos inferiores, sugerente de enfermedad pulmonar intersticial, sin panalización. Nódulo pulmonar sólido de 24 mm en su eje mayor, de bordes bien delimitados y contornos lobulados, ubicado en el segmento basal lateral del lóbulo inferior izquierdo (imagen 282), comprimiendo al bronquio segmentario. No se identifican calcificaciones en su interior. No se identifican otros nódulos mayores a 4 mm. Superficies pleurales sin alteraciones. Corazón de tamaño normal. No hay derrame pericárdico. Ateromatosis cálcica coronaria. Grandes vasos mediastínicos de trayecto y calibre normales. Tortuosidad de la arteria aortica descendente. Ateromatosis cálcica aortica y de los vasos supraaórticos. Ausencia de representación de la vena yugular interna derecha, vena yugular interna izquierda de pequeño tamaño. Ambas venas subclavias se ven permeables, con buena representación. Tronco venoso izquierdo se presenta permeable, con estenosis relativa previo a la confluencia con la vena cava superior, la cual es permeable. A nivel de la vena cava superior, se identifica una imagen hipodensa, endoluminal, de disposición excéntrica, que se extiende hacia el tercio proximal del tronco braquiocefálico derecho, determinando moderada estenosis luminal. No se observan linfonodos mediastínicos aumentados de tamaño. Nódulos de Schmörl en los cuerpos vertebrales T4-T5 Y T6. Fracturas con acuñamiento anterior en el cuerpo vertebral T5. En las imágenes del abdomen superior incidentalmente se observa, ambos riñones disminuido de tamaño, atróficos con múltiples quistes en su interior
Impresión: Nódulo pulmonar del LII con características sospechosas de una lesión neoplásica. Moderada estenosis y aspecto de trombosis venosa antigua parcialmente recanalizada en vena cava superior que se extiende hacia el tronco braquiocefálico derecho, ausencia de representación de la vena yugular interna derecha, estenosis relativa del tronco venoso izquierdo. Enfermedad pulmonar difusa, con elementos de fibrosis. Ateromatosis cálcica aortocoronaria. Fractura por acuñamiento en T5.